TC de tórax

Antecedentes:
Tumor renal derecho.

Descripción de hallazgos:
Artefacto en movimiento respiratorio, que limita parcialmente examen. Árbol traqueobronquial principal permeable. No identifico focos de condensación. Nódulo pulmonar sólido de 8 mm, aplanado y adosado a la cisura menor, en el segmento anterior del lóbulo superior derecho (imagen 184). Nódulo pericisural de 3 mm en lóbulo inferior izquierdo (imagen 192). No identifico otros nódulos mayores de 3 mm. Grandes vasos mediastínicos de calibre conservado. Placas ateromatosas en aorta y troncos supraaórticos. Corazón de tamaño conservado. Calcificaciones coronarias. Pericardio fino, sin derrame. Superficies pleurales sin alteraciones. Linfonodos mediastínicos menores de 10 mm. Linfonodos periesofágicos inferiores de hasta 7 mm. Tiroides aumentada de tamaño, con nódulos hipodensos de hasta 15 mm. Pequeña hernia hiatal.

Impresión diagnóstica:
Nódulo pulmonar derecho aplanado, de naturaleza indeterminada. Ateromatosis aórtica, supra aórtica y de vasos coronarios. Bocio tiroideo. Hernia hiatal.